TC de tórax

Hallazgos:
Árbol traqueo-bronquial principal permeable. Opacidades redondeadas en vidrio esmerilado en ambos lóbulos inferiores y en el segmento apicoposterior de lóbulo superior izquierdo. No se identifican nódulos pulmonares sospechosos de malignidad. Superficies pleurales y pericardio sin alteraciones. Corazón de tamaño normal. Grandes vasos mediastínicos de calibre conservado. Reservorio de quimioterapia pectoral derecho con extremo distal del catéter en vena cava superior. No se identifican adenopatías mediastínicas. Esqueleto torácico sin lesiones de aspecto agresivo.

Impresión:
Hallazgos altamente sugerentes de neumonía COVID 19.